HALLAZGOS:
Aorta torácica de calibre y trayecto conservados en todos sus segmentos. Con pequeñas placas ateromatosas calcificadas que no determinen estenosis hemodinámicamente significativa. No se identifican imágenes sugerentes de disección, hematoma ni úlceras. Tronco de la arteria pulmonar mide 23 mm de diámetro. Corazón de tamaño normal. Calcificaciones en arterias coronarias. Linfonodos mediastínicos de tamaño normal. Superficies pleurales y pericardio sin alteraciones. Árbol traqueo-bronquial principal permeable. Pulmones adecuadamente insuflados, sin imágenes de condensación ni nódulos sospechosos mayor de 6 mm. Esqueleto torácico sin lesiones infiltrativas evidentes. Hernia hiatal por deslizamiento.

IMPRESIÓN DIAGNÓSTICA:
Ateromatosis aortocoronaria. Hernia hiatal.